Informe de TC de tórax

Descripción de hallazgos:
Árbol traqueo bronquial principal permeable. Pequeño traqueocele de 4mm (imagen 11). Pulmones adecuadamente insuflados, sin imágenes de condensación. Persiste nódulo en el segmento apical del lóbulo superior derecho (imagen 30), sin cambios respecto a estudio previo. No se identifican otros nódulos mayores de 5 mm. Superficies pleurales sin alteraciones. Corazón levemente aumentado de tamaño. Pericardio sin alteraciones. Grandes vasos mediastínicos de trayecto y calibre conservados. Linfonodos paratraqueales bilaterales prevasculares aumentados en número. Cambios degenerativos multisegmentarios en el esqueleto torácico.

Impresión:
Nódulo pulmonar derecho sin cambios respecto a estudio previo.